INFORME DE TC DE TÓRAX

HALLAZGOS:
Árbol tráqueo bronquial principal permeable. No se observan focos de condensación. Nódulo calcificado de 2 mm en el segmento superior de lóbulo inferior izquierdo. No se observa derrame pleural ni neumotórax. No se observa linfonodos mediastínicos aumentados de tamaño. Silueta cardiaca de tamaño normal. Grandes vasos mediastínicos de calibre conservado.

IMPRESIÓN:
Pequeño nódulo calcificado de aspecto benigno pulmonar izquierdo.